Hallazgos:
Catéter con reservorio en pared torácica izquierda, extremo distal en vena braquiocefálica izquierda Tráquea y bronquios principales permeables, con leve engrosamiento de las paredes. Sin imágenes de condensación ni nódulos mayores de 4 mm. Atelectasias subsegmentarias basales derechas, sin mayores cambios. Focos de vidrio esmerilado asociado a bronquiectasias en lóbulos inferiores, compatibles con cambios post-actínicos, sin cambios. Superficies pleurales y pericardio sin alteraciones Corazón y grandes vasos mediastínicos de trayecto y calibre conservados. No se observan linfonodos mediastínicos aumentados de tamaño. Estómago ascendido con anastomosis esofagogástrica, sin cambios Tiroides sin alteraciones Esqueleto torácico con cambios degenerativos vertebrales. Sin lesiones traumáticas ni líticas

Impresión diagnóstica:
Sin cambios respecto a examen previo Sin evidencias de diseminación intratorácica Cambios post-actínicos en lóbulos inferiores